INFORME DE TC DE TÓRAX
HALLAZGOS: Árbol traqueo-bronquial principal permeable. Pulmones adecuadamente e insuflados, sin imágenes de condensación. Nódulo calcificado de 4 mm (127) en segmento superior del lóbulo inferior derecho, benigno. Superficies pleurales y pericardio sin alteraciones. Corazón de tamaño normal. Grandes vasos mediastínicos de calibre y trayecto conservado. escasas calcificaciones parietales en aorta descendente. No se observan adenopatías mediastínicas. Espondilosis dorsal. No se observan imágenes infiltrativas evidentes en el esqueleto torácico.
IMPRESIÓN: Ateromatosis aórtica. Espondilosis dorsal.